TC DE TÓRAX

HALLAZGOS:
Aorta torácica de calibre y trayecto conservados en todos sus segmentos. Trombos en la pared de la aorta descendente. Placas de ateroma con calcificaciones aórticas. Tronco de la arteria pulmonar de 25 mm de diámetro. Corazón de tamaño normal. Calcificaciones de arterias coronarias. Calcificaciones de la válvula mitral. Linfonodos mediastínicos de tamaño normal. Algunos linfonodos mediastínicos se encuentran calcificados. Linfonodos hiliares derecho aumentados de tamaño, miden hasta 9 mm de diámetro menor. Superficies pleurales y pericardio sin alteraciones. Árbol traqueo-bronquial principal permeable. Bandas de parénquima en el lóbulo superior izquierdo, posiblemente cicatriciales. Pulmones sin imágenes de condensación. Atelectasias subsegmentarias en lóbuos inferiores. Nódulo espiculado e 9 mm en el segmento apical del lóbulo superior derecho. Nódulo ovalado a nivel del segmento posterior del lóbulo superior derecho de aproximadamente 12mm. Esqueleto torácico sin lesiones.

IMPRESIÓN:
Trombos de la aorta descendente en su tercio inferior. Ateromatosis cálcica de la aorta y arterias coronarias. Calcificaciones de la válvula mitral. Nódulos pulmonares sólidos inespecíficos. Adenopatías hiliares a derecha. Adenopatías mediastínicas calcificadas.